TC de tórax
Hallazgos: Árbol tráqueo-bronquial principal permeable. Grandes vasos mediastínicos de trayecto y calibre normal. Pulmones bien insuflados, sin imágenes de condensación. Se observan nódulos en los siguientes segmentos: · Apicoposterior del LSI: 5 mm. · Anterior LSI: 6 mm. · Lingular inferior: 3 mm · Superior del LII: 3 mm. · Basal anteromedial del LII: 8 mm No se observa derrame pleural. No se observa linfonodos mediastínicos aumentados de tamaño. Corazón de tamaño normal.
Impresión: Nódulos sólidos en LSI y LII de naturaleza indeterminada.